INFORME DE TC DE TÓRAX

HALLAZGOS:
Árbol traqueo-bronquial principal permeable. Leve dilatación bronquial bibasal. En comparación con estudio previo se observa vidrio esmerilado difuso bilateral, con resolución completa de los focos de condensación. Resolución del derrame pleural. No se observa derrame pericárdico. Calcificaciones pleurales en el lóbulo superior a derecha. Corazón de tamaño normal. Grandes vasos mediastínicos de trayecto y calibre normales. Ateromatosis parcialmente calcificada en arco aórtico, vasos supraaórticos y arterias coronarias. No se observa adenopatías mediastínicas. Se ha retirado catéter venoso central derecho. Resto del estudio sin cambios.

IMPRESIÓN:
Resolución los focos de condensación bilaterales. El compromiso pulmonar actualmente corresponde a vidrio esmerilado difuso. Resolución del derrame pleural bilateral. Resto del estudio sin cambios.